Tomografía computada de tórax
Hallazgos: Árbol tráqueo bronquial principal permeable. No se observan imágenes de condensación ni nódulos mayores a 4 mm. Derrame pleural derecho asociado a atelectasia pasiva y fenómenos atelectásicos subsegmentarios basales izquierdos. Corazón de tamaño normal. Pericardio sin alteraciones. Grandes vasos mediastínicos de calibre y trayecto conservado. No se observa linfonodos mediastínicos aumentados de tamaño. Esqueleto torácico sin lesiones destructivas.
Impresión diagnóstica: Derrame pleural derecho leve y atelectasias bilaterales.